Informe de TC de tórax

Hallazgos:
Arbol tráqueo bronquial principal permeable. Enfisema de predominio paraseptal en las regiones superiores. No se observan imágenes de condensación. Opacidad nodular en vidrio esmerilado en la periferia del lóbulo inferior izquierdo que mide 5 mm. (imagen 75), en el mismo corte se identifica una imagen paracisural en lóbulo inferior izquierdo que mide 4 mm. que podría corresponder a un linfonodo. En segmento ápico posterior izquierdo se identifica un nódulo calcificado de 4.5 mm. (imagen 32). Superficies pleurales y pericárdicas sin alteraciones. Corazón de tamaño normal. Grandes vasos mediastínicos de trayecto y calibre conservado. Tronco arteria pulmonar mide 25 mm. No se observan linfonodos mediastínicos aumentados de tamaño, algunos linfonodos hiliares derechos parcialmente calcificados. Glándula tiroides sin alteraciones. Esqueleto torácico sin lesiones traumáticas ni infiltrativas evidentes. El cuerpo vertebral dorsal T7 se identifica un pequeño foco de enostosis de 4 mm. Espondilosis dorsal.

Impresión diagnóstica:
Enfisema pulmonar. Signos de bronquiolitis respiratoria. Pequeña opacidad nodular en vidrio esmerilado de naturaleza indeterminada. Se sugiere controlar.